TOMOGRAFÍA COMPUTADA DE TÓRAX

HALLAZGOS:
Vía aérea principal permeable. Persisten algunas pequeñas impactaciones mucosas en la vía periférica de los segmentos basales. No se observa imágenes de condensación. Nódulos subpleurales en los segmentos superior del lóbulo inferior derecho, mide actualmente 8 mm (antes 5 mm, imagen 202) y basal posterior del lóbulo inferior derecho mide 6 mm (antes de 5 mm, imagen 205). Nódulo en el segmento anterior del lóbulo superior derecho mide 5 mm (antes de 3 mm, imagen 152). Nódulo subpleural en el segmento anterior de lóbulo superior izquierdo mide 3 mm (antes de 2 mm, imagen 170). Nódulos en el lóbulo superior izquierdo miden ambos 4 mm (antes de 2 mm, imágenes 124 y 149). Pequeños nódulos calcificados derechos, sin variaciones Pericardio sin alteraciones No se observa derrame pleural. Corazón de tamaño normal. Calcificaciones coronarias. Grandes vasos mediastínicos permeables. Calcificaciones parietales aórticas y en troncos supraaórticos. Reservorio de quimioterapia con extremo de catéter en vena cava superior. No se observa adenopatías mediastínicas. Esqueleto torácico sin lesiones de aspecto agresivo.

IMPRESIÓN DIAGNÓSTICA:
Aumento de tamaño de todos los nódulos pulmonares bilaterales. Ateromatosis aortocoronaria.